TOMOGRAFÍA COMPUTADA DE TÓRAX
HALLAZGOS: Árbol traqueo-bronquial principal permeable. Nódulos pulmonares de 4 y 3 mm en el segmento superior del lóbulo inferior derecho (imágenes 150,152). Pequeño nódulo de 3 mm en el segmento basal lateral del lóbulo inferior izquierdo (imagen 210). Tenue nódulo en vidrio esmerilado de 6 mm en el segmento lateral del lóbulo medio (imagen 168). Superficies pleurales y pericardio sin alteraciones. Corazón de tamaño normal. Grandes vasos mediastínicos de trayecto y calibre normales. Esófago proximal con contenido líquido, sin evidencias de compresión extrínseca. No se observa linfonodos mediastínicos aumentados de tamaño. Esqueleto torácico sin lesiones.
IMPRESIÓN: Pequeños nódulos pulmonares bilaterales de naturaleza indeterminada.